TC de tórax

Descripción de hallazgos:
Árbol traqueo-bronquial principal permeable. No se observa focos de condensación ni nódulos sospechosos. Atelectasias subsegmentarias bibasales. Leve derrame pleural bibasal, no loculado. Corazón de tamaño conservado. No se observa derrame pericárdico. Grandes vasos mediastínicos de calibre y trayecto conservados. No se observa linfonodos mediastínicos mayores a 10 mm. Esqueleto torácico sin lesiones agresivas evidentes.

Impresión diagnóstica:
Atelectasias basales bilaterales. Leve derrame pleural bilateral.